Informe de TC de tórax

Hallazgos:
Árbol traqueo-bronquial principal permeable. Enfisema de los compartimentos cervicales profundos, con extensión hacia el mediastino superior. No se identifican en forma categórica cuerpo extraño. No se identifica imágenes de condensación ni nódulos sospechosos. Bandas atelectásicas subsegmentarias basales derechas. Superficies pleurales y pericardio sin alteraciones. Corazón de tamaño normal. Tronco de la arteria pulmonar dilatado, mide 32 mm. El resto de los grandes vasos mediastínicos de trayecto y calibre conservado. Mínima ateromatosis calcificada del arco aórtico. No se observan linfonodos mediastínicos aumentados de tamaño. Fracturas antiguas del 7º al 9º arcos costales anteriores derechos.

Impresión:
Enfisema de los compartimentos cervicales profundos, con extensión al mediastino superior, sugerente perforación esofágica. Dilatación del tronco arteria pulmonar. Mínima ateromatosis calcificada aórtica.